TC de tórax

Hallazgos:
En el territorio pulmonar vascular no se observan defectos de llene que sugieran tromboembolismo. El tronco de la arteria pulmonar es de calibre normal. Corazón de tamaño normal. La relación ventrículo derecho - ventrículo izquierdo es menor de 1. Aorta torácica de trayecto y calibre conservado. Placas de ateroma en la pared aórtica, tronco supraaórticos y de arterias coronarias. Traquea y bronquios permeables, de calibre normal. Atelectasias basales posteriores bilaterales. No se observan nódulos sospechosos. No se observa derrame pleural. Linfonodos hiliares y mediastìnicos de tamaño normal. Cambios degenerativos de columna dorsal. Leve disminución de altura del cuerpo vertebral de T8 y de T12. Aplastamiento del cuerpo vertebral de T1.

Impresión:
Examen sin hallazgos sugerentes de tromboembolismo pulmonar. Arteriosclerosis aórtica y coronaria. Atelectasias basales posteriores bilaterales. Aplastamiento del cuerpo vertebral de L1.